TC DE TÓRAX

DESCRIPCIÓN DE HALLAZGOS:
Tráquea y bronquios permeables. Secreciones en la tráquea. Enfisema pulmonar centrolobulillar mayor en los lóbulos superiores. Atelectasia parcial en el lóbulo medio y segmento lingular superior. No se observan focos de condensación ni nódulos sospechosos. Superficies pleurales normales, sin derrame. Grandes vasos mediastínicos de trayecto conservado. Aterosclerosis aórtica. Dilatación en el cayado aórtico con diámetro máximo de 42 mm. El tronco de la arteria pulmonar mide 2.7 cm. Corazón prominente en el ventrículo izquierdo. Pericardio sin alteraciones. Placas de ateroma calcificadas en la pared aórtica y en arterias coronarias. Linfonodos hiliares y mediastínicos de tamaño normal. Glándulas tiroides de tamaño conservado. No se observan lesiones óseas destructivas.

IMPRESIÓN DIAGNÓSTICA:
Enfisema pulmonar. Atelectasia parcial en el lóbulo medio y la língula. Ateroesclerosis aórtica y coronaria. Dilatación del cayado de la aorta.